Hallazgos: Vía aérea permeable. Parénquima pulmonar de estructura alterada con opacidades reticulares bilaterales y extenso panal de abeja de predominio basal y periférico, asociado a bronquiectasias por tracción. Además, se observa enfisema centrolobulillar difuso, de predominio en ambos lóbulos superiores. No observo imágenes de condensación Nódulo pulmonar sólido calcificado de 3mm en el segmento apicoposterior del lóbulo superior izquierdo. No se identifica derrame pleural ni neumotórax. Vasos mediastinicos de trayecto conservado. La aorta ascendente mide 32mm y la descendente mide 23mm. Tronco de la arteria pulmonar mide 29mm. Corazón de tamaño conservado. Se observan placas de ateroma calcificadas en aorta torácica, ramas supraaorticas, abdominales y coronarias. Pericardio sin alteraciones. No se identifican linfonodos mediastinicos, axilares o parietales mayores de 10mm.
Impresión: Enfermedad pulmonar difusa con patrón UIP. Enfisema centrolobulillar. Ateroesclerosis de aorta y sus ramas supraaorticas, abdominales y coronarias.